Informe de TC de tórax
Hallazgos: Árbol tráqueo-bronquial principal permeable. Pequeño traqueocele de 5 mm. Grandes vasos mediastínicos de trayecto y calibre normal. Algunas placas de ateroma calcificadas en aorta y arterias coronarias. Pulmones con múltiples nódulos y masas distribuídas al azar en todos los lóbulos de hasta 42 mm en el segmento basal lateral del lóbulo inferior izquierdo. El nódulo de 28 mm ubicado en el segmento superior del LID presenta un halo de vidrio esmerilado y engrosamiento septal. Otro pequeño foco en vidrio esmerilado adyacente a este nódulo. No se observa derrame pleural. Linfonodos mediastínicos aumentados de tamaño, algunos con calcificaciones, los mayores paratraqueales superiores e inferiores y retrocrurales. Corazón de tamaño normal. Leve derrame pericárdico. Pequeña hernia de Bochdalek izquierda con contenido adiposo. No se observan lesiones óseas destructivas.
Impresión: Nódulos y masas pulmonares bilaterales compatibles con implantes secundarios, uno de ellos a derecha con sangramiento periférico. Adenopatías mediastínicas. Ateromatosis aortocoronaria.